Tomografía computada de tórax

Hallazgos:
En el territorio vascular pulmonar no se observan defectos de llene que sugieran tromboembolismo. El tronco de la arteria pulmonar mide 19 mm. Corazón de tamaño normal. La relación ventrículo derecho-ventrículo izquierdo es menor de uno. Linfonodos hiliares y mediastínicos sin alteraciones. Ateroesclerosis aórtica. Tráquea y bronquios permeables, de calibre conservado. No se observan focos de condensación ni nódulos mayores de 3 mm de diámetro. Signos de enfermedad pulmonar intersticial caracterizado por opacidades lineales de predominio cortical, leve aumento de densidad en vidrio esmerilado, bronquiectasias por tracción en algunas zonas y focos de panalización escasos en las regiones inferiores de ambos pulmones.. Cambios degenerativos y aplastamientos vertebrales parciales secundario a osteopenia.

Impresión:
Examen sin hallazgos de tromboembolismo pulmonar. Signos de enfermedad pulmonar intersticial fibrosa inicial. Ateroesclerosis aórtica.